HALLAZGOS:
Vía aérea principal permeable. No se observa imágenes de condensación. No se observa derrame pleural ni neumotórax. Pequeños nódulos pulmonares izquierdos de 2 mm. Grandes vasos mediastínicos de trayecto y calibre conservado, con extensas placas de ateroma parcialmente calcificadas parietales aórticas. Corazón de tamaño normal. Linfonodos cervicales, axilares, mediastínicos y retrocrurales bilaterales, los mayores en la región cervical izquierda, de hasta 34 mm. Adenopatías mamarias izquierdas de hasta 10 mm

IMPRESIÓN:
Adenopatías cervicales, axilares y mediastínicas bilaterales. Pequeños nódulos pulmonares izquierdos de naturaleza indeterminada. Ateromatosis cálcica aórtica.